TC DE TÓRAX

HALLAZGOS:
Tráquea y bronquios principales permeables. Dilatación bronquial cilíndrica de los lóbulos superiores, sin cambios. Engrosamiento pleuroparenquimatoso irregular de ambos ápices, sin cambios. Nódulos calcificados bilaterales, benignos. No han aparecido nódulos sospechosos ni condensaciones. Leve derrame pleural bilateral. Corazón de tamaño normal. Pericardio fino. Grandes vasos mediastínicos de trayecto y calibre normal. Leve ateromatosis aórtica. Leve dilatación de arterias bronquiales. No se observan linfonodos aumentados de tamaño. Esqueleto tóracico sin lesiones traumáticas ni destructivas.

IMPRESIÓN DIAGNÓSTICA:
Sin evidencia de diseminación torácica. Leve derrame pleural bilateral. Leve ateromatosis aórtica.